Informe de TC de tórax
Hallazgos: Tubo traqueal con extremo distal de 37 mm de la carina. Engrosamiento pleural espontáneamente denso bilateral concordante con pleurodesis reciente, con parte de contenido denso rellenando lóculos pleurales en lóbulo superior derecho de hasta 55 mm, conformando niveles hidroaéreos. Tubos de drenaje pleural de inserción basal, con extremo distal medio posterior del hemicampo a derecha y posterosuperior a izquierda. El tubo de drenaje pleural izquierdo a nivel de su ingreso a la cavidad pleural se observa acodado, con significativa disminución de calibre a este nivel. Severo hidroneumotórax derecho loculado, con predominio del componente aéreo, de mayor cuantía respecto a estudio previo. Severo hidroneumotórax izquierdo, también con predominio del componente aéreo, de mayor magnitud respecto a estudio previo. Mayor extensión y densidad de las condensaciones pulmonares bilaterales que comprometen casi la totalidad de los lóbulos inferiores, la que han aumentado tamaño en el lóbulo superior izquierdo. Atelectasias casi completa del lóbulo medio y língula. Se ha agregado leve derrame pericárdico. Catéter venoso yugular derecho con extremo distal en unión cavo atrial. Catéter venoso epicutáneo derecho con extremo distal en el tronco braquiocefálico derecho. Sonda enteral con extremo distal en fondo gástrico. Aparición de moderado enfisema de partes blandas de la pared torácica derecha y región cervical posterolateral derecha. Resto sin cambios significativos que consignar.